Tomografía computada de tórax

Hallazgos:
Vía aérea principal permeable. Se han resuelto las imágenes de relleno alveolar nodular peribroncovasculares y centrolobulillares descritas en examen previo, no han aparecido opacidades nuevas. Persiste nódulo en el segmento lateral del lóbulo medio, mide 13 mm. Superficies pleurales y pericardio sin alteraciones. Corazón de tamaño normal. Grandes vasos mediastínicos de trayecto y calibre normales. No se observan linfonodos mediastínicos aumentados de tamaño. Esqueleto torácico sin lesiones. Catéter venoso central yugular izquierdo con extremo distal en vena cava superior.

Impresión:
Disminución de tamaño de nódulo del pulmón derecho. Resolución de los focos de bronquiolitis y relleno alveolar.